Hallazgos:
Se logra adecuado contraste a nivel de arteria pulmonar y ramas segmentarias. No se observan defectos de llene sugerentes de trombos. Arteria pulmonar a nivel de la bifurcación de calibre normal, mide 28 mm., Resto de grandes vasos mediastínicos de trayecto y calibre normal. Calcificaciones parietales aórticas. Cámaras cardiacas de tamaño normal, sin desviación de septo y con relación VD/VI menor a 1. Árbol tráqueo-bronquial principal permeable. Engrosamiento del intersticio interlobulillar predominantemente en regiones bibasales. Importante elevación de ambos hemidiafragmas, mayor a derecha. Atelectasia pulmonar bibasal. Derrame pleural laminar derecho. No se observa linfonodos mediastínicos aumentados de tamaño. Importante ascitis. Higado disminuido de tamaño, de contorno nodular.

Impresión diagnóstica:
Examen negativo para tromboembolismo pulmonar. Elevación de los hemidiafragmas por ascitis abdominal, atelectasia basal. Derrame pleural laminar derecho. Signos de daño hepático crónico e hipertensión portal.